HALLAZGOS:
Árbol traqueo-bronquial principal permeable. No se observan focos de condensación. No han aparecido nódulos sospechosos. No se aprecia derrame pleural. Corazón de tamaño normal. Pericardio sin alteraciones Grandes vasos mediastínicos de trayecto y calibre normales. Algunas placas ateromatosas calcificadas en aorta. No se observan linfonodos mediastínicos aumentados de tamaño. Esófago-yeyuno anastomosis sin masas asociadas. Reservorio de quimioterapia la región pectoral derecha con extremo distal del catéter en vena cava superior. Esqueleto torácico sin evidencia de lesiones traumáticas ni destructivas.

IMPRESIÓN:
Examen sin evidencias de diseminación de primario conocido en el tórax. Ateromatosis aórtica.